TC de tórax

Hallazgos:
Tráquea y bronquios principales permeables. En el parénquima pulmonar no se observan focos de condensación. Grandes vasos de calibre normal. En el arteria pulmonar y sus ramas no se observan defectos de llene que sugieran tromboembolismo. El tronco de la arteria pulmonar mide 2.4 cm. Corazón de tamaño normal. La relación ventrículo derecho - ventrículo izquierdo es menor de 1. Linfonodos mediastínicos de tamaño normal.

Impresión diagnóstica:
Examen sin evidencias de tromboembolismo pulmonar.